Hallazgos:
Árbol tráqueo bronquial principal permeable. No se observan imágenes nodulares, focos de condensación, derrame pleural ni neumotórax. Pequeñas bandas de aspecto cicatricial a nivel lingular inferior. Grandes vasos mediastínicos de calibre y trayecto normal, la aorta ascendente mide 33 mm y el tronco del la arteria pulmonar 25 mm. Placas de ateromas calcificadas a nivel de la aorta ascendente, arco aórtico y troncos supra aórticos. Corazón de tamaño normal. No se observa linfonodos mediastínicos aumentados de tamaño. Nódulo hipodenso tiroideo derecho de 10 mm. No se observan lesiones sospechosas en el esqueleto óseo torácico.

Impresión:
Examen sin hallazgos de diseminación intra torácica. Ateromatosis cálcica aórtica y de troncos supra aórticos. Nódulo tiroideo derecho.